Tomografía computada de tórax
Descripción de hallazgos: Reservorio de quimioterapia derecho con catéter ingresado por vía subclavia derecha, con extremo distal en vena cava superior. Árbol tráqueo-bronquial principal permeable. Grandes vasos mediastínicos de trayecto y calibre normal, permeables. Aorta con calcificaciones parietales. Sin variacion placas pleurales calcificadas bilaterales en segmentos anteriores de ambos lóbulos superiores. Nódulo pulmonar de 3 mm en el segmento apical del lóbulo superior derecho, sin cambios. Aparicion de pequeño nodulo periferico de 2 mm en el segmento anterior del LSI. Bandas atelectásicas en la base izquierda. No se observa derrame pleural. No se observa linfonodos mediastínicos aumentados de tamaño. Corazón de tamaño normal. Hernia hiatal por deslizamiento.
Impresión: Control Ca periampular. Nodulo pulmonar estable en tamaño. Aparicion de pequeño nodulo en el segmento anterior del LSI.